Hallazgos:
Árbol traqueo-bronquial principal permeable. Algunas bronquiectasias cilíndricas bilaterales de predominio basal. Pulmones sin imágenes de condensación. Nódulos sólidos derechos, el mayor de 7mm en el segmento a superior del LID (imágenes 143, 184(2) y 207). Superficies pleurales y pericardio sin alteraciones. Corazón de tamaño normal. Grandes vasos mediastínicos de trayecto y calibre normales. Ateromatosis aortica parcialmente calcificada. No se observa linfonodos mediastínicos aumentados de tamaño. Esqueleto torácico sin lesiones.

Impresión:
Nódulos pulmonares derechos, inespecíficos. Ateromatosis aórtica. Bronquiectasias bilaterales.